Hallazgos:
Examen técnicamente adecuado, con buena opacificación de la arteria pulmonar y sus ramas. No se observan defectos de llene en el árbol arterial pulmonar compatibles con trombos. Tronco de la arteria pulmonar de 19 mm de diámetro. Cámaras cardiacas de tamaño conservado, con relación VD/VI < 1. Grandes vasos mediastínicos sin alteraciones. Placas de ateroma calcificadas en el arco aórtico y vasos supraaórticos, sin estenosis significativa. Linfonodos mediastínicos menores a 10 mm. Ascenso de parte del fundus gástrico almediastino posterior. Pericardio sin alteraciones. Leve derrame pleural derecho, de similar magnitud que en el estudio previo. Árbol traqueo-bronquial principal permeable. Pulmones adecuadamente insuflados, sin imágenes de condensación ni nódulos sospechosos. Pequeñas atelectasias subsegmentarias en ambos lóbulos inferiores, mayor a derecha. Esqueleto torácico sin lesiones traumáticas ni infiltrativas evidentes. Persiste la moderada a severa ascitis, sin cambios.

Impresión:
Examen sin evidencias de tromboembolismo pulmonar. Leve derrame pleural derecho, asociado a atelectasias subsegmentarias basales, sin cambios significativos. Ateromatosis de cayado aórtico y vasos supraaórticos. Hernia hiatal. Moderada a severa ascitis, sin cambios.